Tomografía computada de tórax

Descripción de hallazgos:
Fractura de los arcos posteriores de la primera a la octava costilla izquierda. Fractura del cuerpo de la escápula izquierda. Fractura de las apófisis espinosas desde D4 hasta D6. Fractura de las apófisis transversas izquierdas desde D3 hasta D6. Fractura antigua de clavícula izquierda. Árbol traqueo-bronquial principal permeable. Moderado neumotórax izquierdo, con opacidades parenquimatosas bilaterales en vidrio esmerilado, de predominio en el LII. Leve derrame pleural izquierdo. Sin derrame pericárdico. Corazón de tamaño normal. Grandes vasos mediastínicos de trayecto y calibre normales. La arteria vertebral izquierda impresiona hipoplásica. No se observan linfonodos mediastínicos aumentados de tamaño. Enfisema de partes blandas del hemitórax izquierdo posterior. Adecuado alineamiento vertebral a nivel del muro posterior. Cuerpos vertebrales de forma y altura conservadas. Discos intervertebrales de altura y densidad normales, sin protrusiones significativas. Articulaciones interapofisiarias sin cambios degenerativos significativos. Neuroforáminas de amplitud suficiente para la libre emergencia radicular. Canal raquídeo de amplitud normal. Partes blandas paravertebrales sin alteraciones evidentes.

Impresión:
Múltiples fracturas según lo descrito. Moderado hidroneumotórax izquierdo. Las opacidades parenquimatosas bilaterales en vidrio esmerilado pueden corresponder a focos de contusión pulmonar. Enfisema de partes blandas del hemitórax izquierdo posterior.